TC de tórax

Hallazgos:
Árbol tráqueo-bronquial principal permeable. Minimo enfisema paraseptal apical derecho. Grandes vasos mediastínicos de trayecto y calibre normal. Pulmones bien insuflados, sin sombras de condensación. Nódulo calcificado de 3 mm en LMD. No se observa derrame pleural. Linfonodos paratraqueal derecho prominente. Corazón de tamaño normal.

Impresión:
Minimo enfisema paraseptal apical derecho. Nódulo pulmonar benigno.